Informe de TC de tórax
Hallazgos: Artefacto por movimiento respiratorio, lo que degrada la calidad de la imagen. Árbol traqueo-bronquial principal permeable. Pulmones hipoinsuflados. Opacidad nodular de 5 mm en el segmento apical del LSD (imagen 21). Patrón de atenuación en mosaico con disminución del calibre de los vasos en las áreas de menor atenuación, reflejando mosaico de perfusión. Algunas bronquiectasias en segmento anterior del LSD e inferiores bilaterales. Atelectasia parcial y banda atelectásica subsegmentaria basal izquierda. Leve engrosamiento pleural nodular en relación al segmento ápico-posterior del LSI, inespecífico. Corazón aumentado de tamaño, sin poder delimitar la relación VD/VI por no contar con medio de contraste. Importante aumento de calibre del tronco de la arteria pulmonar, hasta 39 mm, y de sus ramas, con relación arteria pulmonar/aorta ascendente mayor a 1. Ateromatosis cálcica aórtica y de vasos supra aórticos. No se observan linfonodos mediastínicos aumentados de tamaño. Tiroides aumentada de tamaño. El istmo mide 3 mm. Enfisema de partes blandas cervicales y dorsales izquierdas. Sonda enteral con extremo distal infradiafragmático. Esqueleto toráxico sin lesiones traumática sin destructivas. Incidentalmente se observa una hernia en la LMSU, con protrusión de asas intestinales.
Impresión diagnóstica: Hallazgos compatibles con hipertensión pulmonar. Corazón aumentado de tamaño. Escasas bronquiectasias bilaterales. Ateromatosis cálcica aórtica y de vasos supra aórticos. Tiroides aumentada de tamaño. Enfisema de partes blandas cervicales y dorsales izquierdas.